Tomografía computada de tórax
Hallazgos: Vía aérea principal permeable. No se observa focos de condensación ni nódulos pulmonares de carácter sospechoso. Bandas pleuroparenquimatosas en los lóbulos inferiores, comprometiendo los segmentos basal anterior derecho, basal anteromedial izquierdo, basal posterior izquierdo y superior izquierdo. Nódulo subpleural en el lóbulo inferior derecho, con respecto a linfonodo intrapulmonar. No se observa derrame pleural ni pericárdico. Grandes vasos mediastínicos de calibre conservado, con placas de ateroma calcificadas parietales en la aorta. Corazón de tamaño normal. Linfonodos mediastínicos de tamaño normal. Sin lesiones óseas de carácter agresivo.
Impresión: Bandas pleuroparenquimatosas en lóbulos inferiores, inespecíficas. Ateromatosis aórtica.